Tomografía computada de tórax
Hallazgos: Vía aérea principal permeable, traqueostomía bien posicionada. Han disminuido significativamente los signos de edema pulmonar, persistiendo leve engrosamiento septal apical bilateral y del intersticio axial. Derrame pleural leve izquierdo y laminar derecho, menor que en examen previo. El foco de condensación apical del lóbulo superior derecho es de leve menor tamaño, presenta densidad líquida y ahora algunas burbujas de gas en el espesor. Los focos de condensación peribroncovasculares del lóbulo medio no han variado significativamente de tamaño, sólo hay leve aumento de tamaño de la cavitación del foco del segmento lateral. Pequeñas imágenes de condensación y centrolobulillares periféricas en el lóbulo inferior derecho, no comparables. Atelectasia parcial basal posterior izquierda. Se ha resuelto la atelectasia del lóbulo inferior derecho.. No se observan linfonodos mayores de 10 mm. Resto del examen sin nuevos hallazgos que consignar.